Informe de TC de tórax
Hallazgos: Árbol tráqueo-bronquial principal permeable. Grandes vasos mediastínicos de trayecto y calibre normal. Pulmones bien insuflados, sin imágenes de condensación ni nódulos. No se observa derrame pleural. No se observa linfonodos mediastínicos aumentados de tamaño. Corazón de tamaño normal. Catéter de quimioterapia con extremo distal en vena cava superior. Placas ateromatosas calcificadas en arco aórtico.
Impresión: Sin evidencias de diseminación intratoracica de su enfermedad de base.